Tomografía computada de tórax
Hallazgos: Árbol traqueo-bronquial principal permeable. Atelectasias en banda de aspecto cicatricial en el segmento superior del lóbulo inferior derecho. Pequeño foco de relleno alveolar en la periferia del segmento basal posterior del lóbulo inferior izquierdo. Han aparecido opacidades nodulares bilaterales mal definidas de disposición centrolobulillar en los lóbulos inferiores, se asocian a leve engrosamiento de las paredes bronquiales. Los nódulos pulmonares sólidos descritos previamente, en el lóbulo superior derecho (imágenes 105, 123, 142), presentan estabilidad en su tamaño. Resto de los nódulos sin aumento en tamaño. Superficies pleurales sin alteraciones. No se observa derrame pleural Pericardio sin alteraciones. Corazón de tamaño normal. Ateromatosis aortocoronaria. Grandes vasos mediastínicos de trayecto y calibre conservados. No se observa linfonodos mediastínicos aumentados de tamaño. Esqueleto torácico sin alteraciones traumáticas ni infiltrativas. Nódulos tiroideos bilaterales.
Impresión diagnóstica: Pequeño foco de relleno alveolar basal izquierdo y signos de bronquiolitis infecciosa bilateral. Pequeños nódulos pulmonares bilaterales sin cambios. Nódulos tiroideos bilaterales.